Tomografía computada de tórax

Hallazgos:
Árbol tráqueo-bronquial principal permeable. Disminución de volumen del campo pulmonar derecho, asociado a extensas áreas de disminución de la densidad del parénquima y bandas fibróticas apicales que traccionan las estructuras bronquiales. También se aprecian algunas bandas fibróticas en el ápice pulmonar izquierdo. Bronquios de paredes engrosadas, algunos con areas obliteradas. Bandas parenquimatosas periféricas en ambos vértices pulmonares , una de ellas de forma nodular en vértice izquierdo mide 9 mm. Nódulos calcificados (2) del LSI de 4 mm. No se observa derrame pleural ni neumotórax. No se observa linfonodos mediastínicos aumentados de tamaño. Grandes vasos mediastínicos de trayecto y calibre normal. Arterias bronquiales prominentes. Placas de ateroma parietales aórticas, algunas con calcificaciones. Arterias bronquiales prominentes. Corazón de tamaño normal, sin derrame pericárdico.

Impresión:
Imágenes de mosaico de perfusión bilateral del parénquima pulmonar con predominio en el campo derecho compatible con bronquiolitis obliterante. Cambios de aspecto cicatricial de ambos lóbulos superiores. Ateromatosis aórtica.